Informe de TC de tórax
Hallazgos: Vía aérea central permeable. Pulmones adecuadamente insuflados. No se observa focos de condensación. Nódulos pulmonares menores de 4 mm en el segmento apical del lóbulo superior derecho, medial del lóbulo medio y basal posterior del lóbulo inferior izquierdo. Opacidad nodular con broncograma aéreo de 6 mm en el segmento basal anterior del lóbulo inferior derecho. Nódulo subpleural de 5 mm en segmento basal posterior del lóbulo inferior derecho. Formación quística de 6 mm en segmento basal anteromedial del lóbulo inferior izquierdo. No se observa derrame pleural ni neumotórax. Grandes vasos mediastínicos de calibre y trayecto conservado, con algunas placas de ateromas calcificadas parietales aórticas. Corazón de tamaño normal. Calcificaciones en arterias coronarias y plano valvular aórtico. No se observa linfonodos mediastínicos ni hiliares aumentados de tamaño. Algunos linfonodos calcificados paratraqueales inferiores derechos. Fracturas consolidadas de los arcos costales 10, 11 y 12. No se observan imágenes sugerentes de otras lesiones óseas traumáticas.
Impresión: Nódulos pulmonares bilaterales de naturaleza indeterminada y pequeña formación quística pulmonar izquierda. Se sugiere controlar. Fracturas costales derecha de aspecto antiguo. Ateromatosis cálcica de aorta y arterias coronarias.